INFORME DE TC DE TÓRAX
HALLAZGOS: Examen técnicamente adecuado, con buena opacificación de la arteria pulmonar y sus ramas. No se observan defectos de llene en el árbol arterial pulmonar. Tronco de la arteria pulmonar de 28 mm de diámetro. Cámaras cardiacas de tamaño conservado, con relación VD/VI < 1. Grandes vasos mediastínicos sin alteraciones. Algunas placas calcificadas aorto-coronarias. Adenopatías prevasculares, paratraqueales bajas y en el hilio pulmonar derecho no confluentes, de hasta 16 mm, sin cambios. No observo derrame pleural ni pericárdico. Árbol traqueo-bronquial principal permeable. Leve engrosamiento y dilatación bronquial. Elevación del hemidiafragma derecho. Disminución del volumen pulmonar derecho asociado a engrosamiento liso del intersticio septal de predominio superior y opacidades en vidrio esmerilado, y consolidación periférica, las cuales han aumentado a izquierda en comparación con estudio previo. Atelectasias subsegmentarias bibasales y pequeño foco retráctil de consolidación periférico en la língula, de similar magnitud. Algunas imágenes cistoideas que pueden corresponder a mínimo enfisema centroacinar y paraseptal. Nódulo calcificado de 6 mm en el segmento lateral del lóbulo medio (imagen 135), de aspecto beningo. Esqueleto torácico sin lesiones traumáticas ni infiltrativas evidentes. Catéter venoso yugular derecho con extremo distal en vena cava superior.
IMPRESIÓN: Examen sin evidencias de tromboembolismo pulmonar. Aumento de las opacidades en vidrio esmerilado a izquierda, probablemente en contexto inflamatorio infeccioso. Adenopatías mediastínicas y en hilio pulmonar derecho, sin cambios.